TC de tórax

Hallazgos:
Árbol traqueo-bronquial principal permeable. Pulmones adecuadamente insuflados, sin imágenes de condensación. Nódulo de 8 mm en lóbulo medio (imagen 104) con calcificación parcial y áreas de densidad adiposa. Nódulo de 4 mm en lóbulo superior derecho con calcificación puntiforme (imagen 48). Superficies pleurales y pericardio sin alteraciones. Corazón de tamaño normal. Grandes vasos mediastínicos de trayecto y calibre normales. Calcificación parietal de la aorta torácica y arterias coronarias. No se observan linfonodos mediastínicos aumentados de tamaño. Esqueleto torácico sin lesiones traumáticas ni infiltrativas evidentes. Severa espondilosis dorsal.

Impresión:
Nódulos pulmonares de aspecto benigno. No observo evidencia de diseminación torácica. Ateromatosis aórtica y coronaria.